TC de tórax

Antecedentes:
Nódulo apical derecho. Se compara con examen de diciembre de 2016.

Hallazgos:
Vía aérea principal permeable. No se observa focos de condensación. Persiste el nódulo pulmonar en vidrio esmerilado del segmento apical del lóbulo superior derecho de 6 mm (imagen 61), sin variaciones respecto a examen previo. Tenue nódulo en el segmento apicoposterior del lóbulo superior izquierdo de 4 mm (imagen 87), sin variaciones. Pequeñas opacidades nodulares subpleurales en los segmentos basales posteriores de los lóbulos inferiores, de aspecto hipoventilatorio. Atelectasia subsegmentaria en el lóbulo medio. No se observa derrame pleural. Grandes vasos mediastínicos de calibre normal. Corazón de tamaño normal. No se observa adenopatías hiliares ni mediastínicas. Pequeña imagen hipodensa de 4 mm en el lóbulo tiroideo derecho. Esqueleto torácico sin lesiones destructivas.

Impresión:
Nódulo en vidrio esmerilado persistente apical derecho, sospechoso de una lesión neoplásica.